TOMOGRAFÍA COMPUTADA DE TÓRAX

DESCRIPCIÓN DE HALLAZGOS:
Árbol traqueo-bronquial principal permeable. Pulmones adecuadamente insuflados, sin imágenes de condensación ni nódulos sospechosos. Opacidades de aspecto atelectásico basales posteriores Derrame pleural laminar izquierdo. Corazón de tamaño normal. Grandes vasos mediastínicos de trayecto y calibre normales. No se observan linfonodos mediastínicos aumentados de tamaño. Esqueleto torácico sin lesiones traumáticas ni infiltrativas evidentes. Sonda nasoenteral con extremo en estómago región antral. Distensión esofágica secundaria a aire en su interior. No se observan engrosamientos parietales. Escaso neumomediastino y enfisema de partes blandas de la región cervical inferior

IMPRESIÓN:
Escasas opacidades atelectásicas basales